TC de tórax
Hallazgos: Árbol tráqueo-bronquial principal permeable. Grandes vasos mediastínicos de trayecto y calibre normal. Pequeñas bandas atelectasicas basales bilaterales. No se visualizan nódulos. Derrame pleural laminar a izquierda. No se observa linfonodos mediastínicos aumentados de tamaño. Corazón de tamaño normal.
Impresión diagnóstica: Atelectasias subsegmentarias basales y derrame pleural laminar asociado a izquierda.